Informe de TC de tórax

Hallazgos:
Aorta torácica de calibre y trayecto conservados en todos sus segmentos. Sin evidencias de hematomas, flaps de disección ni aneurismas. Tronco de la arteria pulmonar de 22 mm de diámetro. Corazón de tamaño normal. Calcificaciones en arterias coronarias. Linfonodos mediastínicos de tamaño normal. Superficies pleurales y pericardio sin alteraciones. Árbol traqueo-bronquial principal permeable. Pulmones adecuadamente insuflados, sin imágenes de condensación ni nódulos sospechosos mayores de 6 mm. Esqueleto torácico sin lesiones infiltrativas. Hígado de forma y tamaño normales con disminución difusa de su densidad.

Impresión diagnóstica:
Calcificaciones en arterias coronarias. Esteatosis hepática